TOMOGRAFÍA COMPUTADA DE TÓRAX
HALLAZGOS: Árbol tráqueo-bronquial principal permeable. Pulmones regularmente insuflados, con banda atelectasica en el segmento basal anterior del lobulo inferior derecho secundaria a ascenso de la cupula frenica. No se observa derrame pleural. No se observa linfonodos mediastínicos aumentados de tamaño. Corazón de tamaño en limite normal-alto. Grandes vasos mediastínicos de trayecto y calibre normal. No se observan lesiones óseas en el segmento evaluado. Cambios degenerativos de la columna dorsal. Linea venosa en vena cava superior.